Informe de TC de tórax
Hallazgos: Árbol tráqueo bronquial principal permeable. Algunas dilataciones bronquiolares focales en el lóbulo medio y lóbulos inferiores, mayor a izquierda. En segmento basal medial del lóbulo inferior derecho se observa nódulo sólido, de forma redondeada, de 10 mm de diámetro (imagen 230, 12 x 8 mm). Se observa otros nódulos, al menos 6, más pequeños, también redondeados, el mayor de 6 mm (imágenes 145, 109, 186, 140, 173) y algunos pequeños nódulos completamente calcificados, benignos. No se observa foco de condensación. Superficies pleurales y pericardio sin alteraciones. Corazón de tamaño normal. Grandes vasos mediastínicos de calibre y trayecto normales. Aorta con calcificaciones parietales a nivel del cayado. No se observa linfonodos mediastínicos de tamaño mayor a 10 mm. Esqueleto torácico sin lesiones líticas ni infiltrativas evidentes. Pequeña hernia hiatal por deslizamiento.
Impresión: Nódulos pulmonares bilaterales, con nódulo de mayor tamaño en el lóbulo inferior derecho, de naturaleza indeterminada. Se sugiere control en 3-6 meses. Pequeñas bronquiectasias bilaterales. Ateromatosis aórtica.